Informe de TC de tórax

Descripción de hallazgos:
Artefactos de movimiento, lo que degrada la calidad de la imagen. Vía aérea principal permeable. Tubo endotraqueal con extremo a aproximadamente a 1.2 cm de la carina. Ascenso del hemidiafragma derecho. Persisten condensación y atelectasia en el lóbulo inferior derecho. Leve derrame pleural izquierdo y leve atelectasia pasiva. No se observa neumotórax. Grandes vasos mediastínicos de trayecto conservado. Aumento de calibre de la arteria pulmonar, mide 35 mm a nivel del tronco. Corazón de tamaño conservado. Linfonodos mediastínicos de tamaño normal. Catéteres venosos yugular derecho y subclavio izquierdo, ambos con extremo en vena cava superior. Sondas enterales con extremo infradiafragmáticos.

Impresión:
Condensación y atelectasia en el lóbulo inferior derecho sin cambios al comparar con examen previo. Leve derrame pleural izquierdo y atelectasia pasiva inferior izquierda sin variaciones. Aumento de calibre del tronco de la arteria pulmonar.